TC de tórax
Descripción de hallazgos: Examen técnicamente adecuado, con buena opacificación de la arteria pulmonar y sus ramas. Se observan múltiples defectos de llenes endovasculares compatibles con trombos en rama principal derecha de la arteria pulmonar, en ramas del segmento anterior y apical del LSD, segmento medial y lateral del lóbulo medio, segmento superior, bronquio intermediario y segmento basal posterior del LID, segmento anterior del LSI, língula y segmento superior, basal anteromedial y basal posterior del LII. Tronco de la arteria pulmonar de 21 mm de diámetro. Relación VD/VI menor a 1. Ambos valores en rango normal. Grandes vasos mediastinicos sin alteraciones. No se observan linfonodos mediastinicos aumentados de tamaño. Corazón de tamaño normal. Superficies pleurales y pericardio sin alteraciones. Arbol traqueo-bronquial principal permeable. Pulmones adecuadamente insuflados, sin imágenes de condensación. Escaso patrón reticular en las zonas más declives, en contexto de decúbito. Opacidad nodular adosado a la pleura de 6,5 mm en el segmento posterior del LII. Esqueleto torácico sin lesiones.
Impresión: Tromboembolismo pulmonar lobar y segmentario sin signos de sobrecarga ventricular derecha.